Hallazgos: Árbol traqueo bronquial principal permeable. No observo focos de condensación ni nódulos mayores a 4 mm. No observo derrame pleural ni pericárdico. Corazón de tamaño normal. Grandes vasos mediastínicos de calibre y trayecto conservados. No observo linfonodos mediastínicos aumentados de tamaño. Esqueleto torácico sin lesiones infiltrativas evidentes.
Impresión diagnóstica: Examen sin hallazgos de significado patológico.